DESCRIPCIÓN DE HALLAZGOS: Marcapasos en región pectoral izquierda, cuyo cable de electrodo se ubica con su extremo terminal en ventrículo derecho, no se identifica fracturas en su recorrido. Árbol tráqueo-bronquial principal permeable. Opacidades lineales en ambos lóbulos superiores, de aspecto residual. Atelectasia segmentaria del lóbulo inferior izquierdo. No se observa imágenes de condensación. Pequeño nódulo de 5 mm en el lóbulo superior derecho. (imagen 168) No se observa derrame pleural. Corazón de tamaño aumentado. Pericardio sin alteraciones. Grandes vasos mediastínicos de trayecto y calibre conservado. Placas ateromatosas marginales, parcialmente calcificadas en vasos supraaórticos, cayado aórtico y aorta torácica descendente. Extensa ateromatosis coronaria. No se observan adenopatías mediastínicas. Esqueleto óseo torácico sin evidencias de lesiones óseas traumáticas ni destructivas. Colelitiasis. Pequeña hernia hiatal por deslizamiento. Nódulo tiroideo en relación al istmo.
IMPRESIÓN: Pequeño nódulo pulmonar derecho, de naturaleza indeterminada. Ateromatosis aórtica, de vasos supraaórticos y coronaria. Colelitiasis. Hernia hiatal.